TC de tórax

Descripción de hallazgos:
Árbol tráqueo-bronquial principal permeable. Pulmones presentan algunas áreas de enfisema centrolobulillar. Bandas densas de aspecto cicatricial en ambos lóbulos superiores y en el lóbulo inferior izquierdo asociadas a bronquiectasias por tracción, sin cambios respecto a estudio previo. Nódulos pulmonares sólidos, el mayor de 3 mm en el segmento basal posterior izquierdo (imagen 123) y segmento posterior del lóbulo superior derecho, estables. No se observa derrame pleural. Pericardio sin alteraciones. Corazón de tamaño normal. Grandes vasos mediastínicos de trayecto y calibre normales. Ateromatosis cálcica aórtica y del troncos supraaórticos. Linfonodos mediastínicos y supraclaviculares izquierdos, sin cambios. Esqueleto torácico sin lesiones traumáticas ni infiltrativas evidentes.

Impresión:
Estudio sin evidencias de diseminación intratorácica de primario conocido. Leve enfisema pulmonar. Ateromatosis cálcica de la aorta y troncos supraaórticos.